Hallazgos:
Vía aérea central principal permeable. Focos de condensación que comprometen todos los lóbulos, de distribución predominante periférica y hacia el aspecto posterior de ambos campos pulmonares, siendo mayor en los lóbulos inferiores. También se observan algunas opacidades en vidrio esmerilado más evidentes en lóbulos superiores. Se asocia a disminución del volumen pulmonar, predominantemente en lóbulos inferiores. Grandes vasos mediastínicos de calibre y trayecto normales. Tronco de la arteria pulmonar mide 21 mm. Aorta torácica con fina calcificación en región sinusal. Superficies pleurales y pericardio sin alteraciones. Pequeña adenopatía prevascular de 11 mm. En resto de los linfonodos mediastínicos menores de 10 mm. Esqueleto torácico sin lesiones agresivas evidentes. Glándula tiroides de aspecto heterogéneo y con nódulos, el mayor a derecha de 8 mm.

Impresión:
Hallazgos altamente sugerentes de neumonía COVID 19. Nódulos tiroideos.